Informe de TC de tórax

Hallazgos:
Tráquea y bronquios principales permeables. No se observa focos de condensación pulmonar. No han aparecido nódulos mayores de 5 mm. Superficie pleural y pericárdica sin alteraciones. Corazón de tamaño normal. Grandes vasos mediastínicos de trayecto y calibre normales. No se identifica linfonodos mediastínicos ni hiliares mayores de 10 mm. No se identifican lesiones óseas infiltrativas.

Impresión:
Sin evidencias de diseminación intratorácica.